Hallazgos:
Aorta torácica de calibre normal en todos sus segmentos visualizados. Presenta leve cantidad de placas ateromatosas hipodensas parcialmente calcificadas en segmento descendente. En particular no se identifican placas ateromatosas en aorta ascendente. Troncos vasculares supraaórticos de configuración habitual, permeables y de calibre normal. Vasos coronarios de origen habitual, permeables en su tercio proximal evaluable. Válvula aórtica de morfología tricúspide, de velos engrosados y con severa calcificación que limita su normal apertura. Grado de calcificación: Severa (1846 Unidades de Agatston). Medidas raíz aórtica: Anillo: 25 x 21 mm. Porción sinusal: 27 x 28 x 28 mm. Unión sino tubular: 25 mm. Área de estenosis en el sístole ventricular: 1,42 cm². Medidas de la aorta torácica Aorta ascendente proximal: 29,7 mm. Aorta ascendente distal 28 mm. Arco 28 mm. Aorta torácica descendente máximo 23 mm. Aorta a nivel del diafragma 20 mm. Corazón de tamaño conservado, con signos de hipertrofia ventricular izquierda. La pared septal mide 15,5 mm y pared lateral 12 mm de espesor. En tres cámaras el VI en diástole mide 40 mm y en sístole 20 mm. No identifico focos de realce patológico del miocardio. Pericardio fino, sin alteraciones. No se observa derrame pleural. No se identifican adenopatías mediastínicas. Vía aérea central permeable. Parénquima pulmonar sin imágenes de condensación ni nódulos pulmonares de aspecto sospechoso. Bandas parenquimatosas biapicales de aspecto residual y finas bandas atelectásicas basales izquierdas. Pequeña imagen quística aérea de pared fina en lóbulo inferior derecho de 7 mm, inespecífica. Esqueleto torácico sin lesiones destructivas evidentes. Cambios degenerativos en columna dorsal.

Impresión:
Esclerosis cálcica valvular aórtica. Leve ateromatosis aórtica, en particular no se identifican placas ateromatosas significativas en aorta ascendente. Signos de hipertrofia ventricular izquierda.